TC DE TÓRAX

HALLAZGOS:
Árbol traqueo-bronquial principal permeable. No se observa focos de condensación ni nódulos pulmonares de carácter sospechoso. Superficies pleurales y pericárdica sin alteraciones. Corazón de tamaño normal. Grandes vasos mediastínicos de calibre normal. No se observa linfonodos hiliares ni mediastínicos aumentados de tamaño. Nódulo mamario izquierdo sólido de 25 mm. Esqueleto torácico sin lesiones traumáticas ni infiltrativas evidentes. Glándula tiroides de densidad heterogénea.

IMPRESIÓN:
Examen sin evidencias de diseminación intratorácica de primario conocido. Nódulo mamario izquierdo.